DESCRIPCIÓN DE HALLAZGOS: Descartar tromboembolismo pulmonar, puérpera 25 días, dolor retroesternal en estudio. Hallazgos. Adecuado contraste de la arteria pulmonar y sus ramas, no se observa defectos de llene sugerentes de trombos. Tronco arterial pulmonar de calibre normal. Corazón de tamaño normal, no se observa derrame pericárdico. No se observaron adenopatías. Líquido pleural laminar bilateral. Vía aérea principal permeable. Banda atelectásica en el segmento medial del lóbulo medio. No se observa condensaciones ni nódulos pulmonares de carácter sospechoso. Esqueleto torácico sin lesiones de carácter agresivo ni traumáticas.
IMPRESIÓN DIAGNÓSTICA: Sin evidencia de tromboembolismo pulmonar.